Informe de TC de tórax
Hallazgos: Traquea y bronquios permeables, de calibre normal. Tubo traqueal bien situado. Enfisema pulmonar centrolobulillar y paraseptal leve en los lóbulos superiores. Condensación en los segmentos posterior y lateral del lóbulo inferior derecho periférica. No se observa derrame pleural. La aorta ascendente mide 34 mm. y la aorta descendente 31 mm. El tronco de la arteria pulmonar principal mide 32 mm. Placa de ateroma calcificada en la pared aórtica y en arterias coronarias. Corazón de tamaño normal. Pericardio sin alteraciones. Linfonodos mediastínicos levemente aumentados de tamaño.
Impresión: Enfisema pulmonar. Condensación en el lóbulo inferior derecho sugerente de un foco infeccioso. Arterioesclerosis aórtica y de arterias coronarias.